Hallazgos:
Importante dilatación del tronco de la arteria pulmonar y sus ramas. El tronco mide 4,7 cm. No se observa defecto de llene sugerente de trombo. Aumento de tamaño global de las cámaras cardiacas. Dilatación de la aorta ascendente. Placas calcificadas en las paredes aórticas. Calcificaciones en arterias coronarias. En ambos pulmones se observa un patrón de atenuación en mosaico. Nódulo de 9 mm de diámetro en el segmento lingular superior. Engrosamiento tisular en la región hiliar derecha que envuelve parcialmente el bronquio del lóbulo medio y bronquios segmentarios con importante disminución de volumen del segmento lateral de este lóbulo. En el espesor de este engrosamiento se observan algunas calcificaciones puntiformes. Bandas atelectásicas en el lóbulo medio. Bronquiectasias cilíndricas y varicosas en el segmento posterior del lóbulo superior derecho. Linfonodos paratraqueales inferiores derechos aumentados de tamaño, alcanzando 2,3 y 1,7 cm de diámetro,

Impresión diagnóstica:
Signos de hipertensión pulmonar. Engrosamiento tisular hiliar derecho estrechando los bronquios del lobulo medio. Posiblemente corresponde a tejido fibroso o inflamatorio perilinfonodos. Ateromatosis cálcica aórtica. Nódulo lingular de naturaleza indeterminada.